INFORME DE TC DE TÓRAX

HALLAZGOS:
Árbol traqueo-bronquial principal permeable. El nódulo sólido del lóbulo inferior izquierdo, de 7 mm de diámetro, no presenta variaciones significativas (imagen 193). No han aparecido nuevos nódulos pulmonares ni focos de condensación. No se identifica derrame pleural ni neumotórax. Superficies pleurales y pericárdicas sin alteraciones. Corazón de tamaño conservado. Grandes vasos mediastínicos de trayecto y calibre normal. Mínima ateromatosis aórtica y coronaria. No han aparecido linfonodos aumentados de tamaño. Esqueleto torácico sin lesiones de aspecto agresivo. Catéter venoso central derecho con extremo distal en vena cava superior.

IMPRESIÓN DIAGNÓSTICA:
Estabilidad del nódulo sólido en el lóbulo inferior izquierdo. Resto sin cambios